INFORME DE TC DE TÓRAX

HALLAZGOS:
Árbol tráqueo-bronquial principal permeable. Grandes vasos mediastínicos de trayecto y calibre normal. Nódulo sólido de 5 mm en el segmento lingular inferior. No se observa derrame pleural. No se observa linfonodos mediastínicos aumentados de tamaño. Corazón de tamaño normal. Reservorio de quimioterapia con extremo distal de catéter en aurícula derecha.

IMPRESIÓN:
Pequeño nódulo lingular de naturaleza indeterminada.